TC de tórax

Hallazgos:
No se observa defectos de llenado sugerente de trombos en arteria pulmonar y sus ramas. La relación ventrículo derecho-izquierdo es menor a 1. El calibre de la arteria pulmonar es normal (23 mm. de diámetro). Corazón de tamaño normal. No se identifica derrame pericárdico. Aorta y grandes vasos mediastínicos de calibre conservado y permeables. No se identifica linfonodos mediastínicos mayores de 10 mm. de diámetro. No se observa focos de condensación en ambos campos pulmonares. No se identifica derrame pleural.

Impresión:
Examen negativo para TEP.